Hallazgos: Vía aérea principal permeable con estenosis traqueal a nivel del opérculo torácico secundario aumento de tamaño del lóbulo tiroideo derecho por nódulo hipodenso de aproximadamente 37 mm de diámetro. Leve dilatación bronquial basal derecha. Pulmones con múltiples focos de vidrio esmerilado en todos los lóbulos pulmonares de predominio periférico, con áreas de condensación y patrón perilobulillar en lóbulo inferior derecho y língula. No identifico nódulos sospechosos. Leve enfisema pulmonar paraseptal. No se observa derrame pleural ni neumotórax. Corazón de tamaño normal, sin derrame pericárdico. Arteria pulmonar de calibre normal. Ateromatosis parcialmente calificada aórtica, de vasos supraaórticos y de arterias coronarias. No identifico adenopatías mediastínicas. Esqueleto torácico sin lesiones de aspecto agresivo.
Impresión: Neumonía multifocal con patrón altamente sugerente de COVID 19. Bocio nodular. Ateromatosis aortica, de vasos supraaórticos y de arterias coronarias.